TOMOGRAFÍA COMPUTADA DE TÓRAX
HALLAZGOS: Árbol traqueo-bronquial principal permeable. Tubo endotraqueal con extremo distal en bronquio fuente derecho. Pulmones adecuadamente insuflados, con áreas de relleno alveolar y vidrio esmerilado de predominio periférico y de base pleural en el segmento apicoposterior , anterior y lingular del LSI. Atelectasia basal izquierda. Múltiples nódulos pulmonares bilaterales, el mayor de ellos subpleural de 16 mm en el lóbulo medio. Superficies pleurales y pericardio sin alteraciones. Corazón de tamaño normal. Grandes vasos mediastínicos de trayecto y calibre normales. La aorta ascendente 31 mm y el tronco de la arteria pulmonar 29 mm. No se observan linfonodos mediastínicos aumentados de tamaño. Lesión esclerótica del arco anterior de la 3era costilla izquierda, de aspecto sospechoso
IMPRESIÓN DIAGNÓSTICA: Focos de condensación multifocal del lóbulo superior e inferior izquierdo, de probable de etiología infecciosa. Nódulos pulmonares bilaterales y lesión esclerótica costal izquierda, sugerentes de compromiso secundario. Atelectasia basal izquierda. Leve congestión pulmonar Intubación monobronquial derecha.